Informe de TC de tórax
Descripción de hallazgos: Vía aérea principal permeable. Pulmones adecuadamente insuflados, sin imágenes de condensación. Nódulos de 5 mm en segmentos basales posteriores de ambos lóbulos inferiores (imagen 179 y 202), el de la izquierda con pequeña calcificación central. Nódulo de 4 mm en el lóbulo superior izquierdo (imagen 120). Los nódulos descritos no han variado y no observo nuevos nódulos. Superficies pleurales y pericardio sin alteraciones. Grandes vasos mediastínicos de calibre conservado. Corazón de tamaño normal. No se observan lesiones óseas destructivas en el esqueleto torácico.
Impresión diagnóstica: Nódulos pulmonares de comportamiento benigno (estables en tamaño por más de 2 años).